Hallazgos:
Examen subóptimo con falta de opacificación de las ramas distales. En estas condiciones no se observa defectos de llene en el árbol arterial pulmonar compatibles con trombos. El tronco de la arteria pulmonar mide 28 mm de diámetro. Cámaras cardiacas de tamaño conservado, con relación VD/VI < 1. Grandes vasos mediastínicos permeables, de trayecto y calibre habitual. Placas calcificadas aórtica y de vasos supraaórticos. No se observa linfonodos mediastínicos mayores a 10 mm en su eje menor. Superficies pleurales y pericardio sin alteraciones. Árbol traqueo-bronquial principal permeable. Tubo traqueal bien posicionado con extremo distal a 26 mm de la carina. El compromiso pulmonar ha aumentado y las áreas de vidrio esmerilado han evolucionado a condensación en todos los lóbulos, con más compromiso de los lóbulos inferiores. Esqueleto torácico sin lesiones de aspecto agresivo. Sonda enteral con extremo distal infradiafragmático. Catéter venoso central yugular derecho con extremo distal en la vena cava superior.

Impresión:
Examen sin evidencia de tromboembolismo pulmonar. Aumento de la extensión y de las condensaciones pulmonares, compatible con progresión de neumonía por covid. Resto del estudio sin variaciones significativas.